Hallazgos:
Tráquea y bronquios permeables. Los nódulos de 5 y 7 mm ubicados en el lóbulo inferior izquierdo no presentan cambios al comparar con estudios anteriores. El nódulo subpleural izquierdo tampoco presenta variaciones. No han aparecido otros nódulos. Enfisema pulmonar. Superficies pleurales normales. Grandes vasos de configuración y calibre conservado. Corazón de tamaño normal. Linfonodos hiliares y mediastínicos sin alteración.

Impresión:
Nódulos pulmonares sin cambios al comparar con estudios previos. Enfisema pulmonar.